TC de tórax

Hallazgos:
Tráquea y bronquios permeables y de calibre normal. En el segmento apical del lóbulo superior derecho, se visualiza un pequeño nódulo de 3 mm de diámetro. No se observan otros nódulos. Superficies pleurales normales. Grandes vasos de configuración y calibre normal. Ateromatosis aórtica y de arterias coronarias. Corazón de tamaño normal. No se observan linfonodos hiliares o mediastínicos aumentados de tamaño. Glándulas suprarrenales normales. En la región mamaria derecha se observa alteración de su estructura, lesiones nodulares, engrosamiento de la piel y retracción del pezón. Adenopatías axilares izquierdas, la mayor de ellas de 2.8 cm. No se observan lesiones óseas.

Impresión:
Neoplasia mamaria. Pequeño nódulo pulmonar apical derecho, de aspecto tomográfico indeterminado. Ateromatosis aórtica y de arterias coronarias. Adenopatías axilares izquierdas.